HALLAZGOS:
Árbol traqueo-bronquial principal permeable. No se observan imágenes de condensación. Los pequeños nódulos pulmonares del lóbulo superior izquierdo que se mantienen sin cambios significativos (imágenes 110 y 132). Opacidad nodular en vidrio de la descrita en estudio previo ya no es evidente (imagen 148). No han aparecido nuevos nódulos pulmonares. Leve enfisema paraseptal de predominio en lóbulos superiores y trazas de enfisema centrolobulillar. Discreto retículo en región posterior del lóbulo inferior derecho, sin cambios. Corazón de tamaño normal. Pericardio sin alteraciones. No se observa derrame pleural. Grandes vasos mediastínicos de trayecto y calibre normales. Pequeñas adenopatías de hasta 5 mm en cadena mamaria derecha, estable. No se observan linfonodos mediastínicos ni hiliares aumentados de tamaño. Reservorio de quimioterapia en región pectoral derecha cuyo extremo distal se encuentra en la aurícula derecha. No se observan lesiones óseas infiltrativas ni destructivas en esqueleto torácico. Resto del estudio sin cambios significativos.

IMPRESIÓN:
Pequeños nódulos pulmonares superiores izquierdos, sin cambios. Leve enfisema pulmonar. Pequeñas adenopatías en cadena interna derecha, estables.